ANTECEDENTES:
Tumor de húmero derecho Obs metástasis. Búsqueda de neoplasia primaria.

DESCRIPCIÓN DE HALLAZGOS:
Vía aérea permeable. No se observan focos de condensación o nódulos sospechosos. Atelectasias basales izquierdas. Mínima cantidad de líquido pleural bilateral. Aorta de trayecto y calibre conservado con placas de ateroma parietales. Aumento calibre de la arteria pulmonar, mide 36 mm. Corazón aumentado de tamaño a expensa de las aurículas. Leve derrame pericárdico. Linfonodos hiliares y mediastínicos de tamaño normal. Osteopenia difusa. Nódulo con densidad partes blandas en la pared torácica superior derecha de 27 mm, con contornos lobulados, en íntima relación y con compromiso del cuello de la cuarta costilla. Una lesión ósea con densidad de partes blandas se observa en los elementos posteriores derechos de T4 que se extiende al canal raquídeo. Otra lesión de similares características se observa en la unión condrocostal de la novena costilla derecha, mide 26 mm. En el húmero derecho se observa una lesión intramedular que compromete principalmente la diáfisis, con pérdida parcial definición de la cortical en la región superior. Fracturas costales derechas y de la novena izquierda con signos de consolidación en evolución.

IMPRESIÓN DIAGNÓSTICA:
Lesiones óseas compatibles con implantes secundarios. Cardiomegalia. Aumento de calibre de la arteria pulmonar